TC de tórax

Descripción de hallazgos:
Árbol traqueo-bronquial principal permeable. Persisten pequeños nódulos pulmonares, el mayor de 6 mm en el lóbulo medio, sin cambios respecto a examen previo. Pequeña opacidad asociada a bronquiectasias en el LID, de aspecto cicatricial. Superficies pleurales y pericardio sin alteraciones. Corazón de tamaño normal. Grandes vasos de trayecto y calibre normales. Leve ateromatosis cálcica aórtica. Linfonodos mediastínicos e hiliares de tamaño conservado. Nódulo tiroideo izquierdo de 9 mm, sin cambios respecto a examen previo. Marcada espondilosis de la columna dorsal.

Impresión diagnóstica:
Nódulos pulmonares, estables respecto a control previo.